Tomografía computada de tórax
Hallazgos: Traquea y bronquios principales permeables, ya no se observa nódulo traqueal visible en estudio previo. En ambos campos pulmonares persisten los múltiples nódulos similares que en el estudio previo, el de la región medial del lóbulo superior izquierdo persiste en 50 mm y del segmento lingular inferior mide 18 mm. No se observan nuevos nódulos. Persisten adenopatías mediastínicas axilares y supraclaviculares, en similar número. Si bien se advierte un aumento de tamaño de una adenopatía axilar izquierda, que en el estudio previo medía 33 mm y en el estudio actual mide 53 mm, y una adenopatía infraclavicular izquierda, que en el estudio previo medía 20 mm y en el actual 29 mm. Una adenopatía axilar derecha medía 26 mm y en el estudio actual 32 mm. Aorta y arteria pulmonar de calibres normales. No observo imágenes de tromboembolismo, derrame pleural ni neumotórax.
Impresión: Control de enfermedad neoplásica diseminada, imagen de nódulo endotraqueal ya no es visible. Aumento de tamaño de adenopatías axilares bilaterales y supraclavicular izquierda. Estabilidad de los nódulos pulmonares bilaterales.